Informe de TC de tórax

Hallazgos:
Examen técnicamente adecuado, con buena opacificación de la arteria pulmonar y sus ramas. No se observa defectos de llene en el árbol arterial pulmonar compatibles con trombos. El tronco de la arteria pulmonar mide 24 mm de diámetro. Cámaras cardiacas de tamaño conservado, con relación VD/VI < 1. Grandes vasos mediastínicos de trayecto y calibre habitual. Ateromatosis mixta aórtica. Linfonodos hiliares discretamente aumentados de tamaño. Superficies pleurales y pericardio sin alteraciones. Arbol traqueo-bronquial principal permeable. Opacidades parenquimatosas en vidrio esmerilado de distribución predominantemente periférica en ambos lóbulos superiores, asociado a pequeños focos de condensacion en la língula y en el segmento ápico posterior del LSI. Focos de condensación en el aspecto posterior de ambos lóbulos inferiores, asociado a discreta dilatación bronquial y signos de pérdida de volumen. Esqueleto torácico sin lesiones de aspecto agresivo.

Impresión:
Examen sin evidencia de tromboembolia pulmonar. Hallazgos altamente sospechosos de neumonía por COVID 19, con signos de organización en los lóbulos inferiores. Ateromatosis aórtica.